Tomografía computada de tórax

Hallazgos:
Vía aérea principal permeable. Mínima dilatación bronquiolar en lóbulos inferiores. En comparación a estudio previo se han resuelto los focos de atenuación en vidrio esmerilado bilaterales, así como también el mosaico. Enfisema centrolobulillar leve. No se observa focos de condensación ni nódulos sospechosos. No hay presencia de derrame pleural. Corazón de tamaño normal. Pericardio sin alteraciones. Calcificaciones en el trayecto de las arterias coronarias. El tronco de la arteria pulmonar es de calibre normal. Resto de grandes vasos mediastínicos de trayecto y tamaño conservado. Escasas calcificaciones parietales aórticas y en troncos supraaórticos. No se observa linfonodos aumentados de tamaño. Esqueleto torácico sin lesiones infiltrativas evidentes. Tiroides levemente aumentada de tamaño, con un nódulo calcificado a derecha. Lesión hipodensa cortical renal derecha de 20 mm, posiblemente quiste.

Impresión:
Resolución del vidrio esmerilado bilateral. Mínimo enfisema pulmonar. Ateromatosis aórtica y coronaria.